TOMOGRAFÍA COMPUTADA DE TÓRAX
DESCRIPCIÓN DE HALLAZGOS: Se observa una atelectasia del lóbulo superior derecho, con una imagen nodular central de 17 mm, parcialmente calcificada asociada a bronquiectasias que impresionan de origen cicatricial. Bronquiectasias del segmento superior del lóbulo inferior derecho. Grandes vasos mediastínicos de trayecto y calibre normal. Se demuestra origen común de la subclavia derecha y carótida común izquierda como variante anatómica. Pulmones bien insuflados, sin imágenes de condensación. Se observa un patrón de atenuación en mosaico de perfusión. Múltiples pequeño nódulos menores de 5 mm calcificados. No se observa derrame pleural. Calcificación pleural a derecha de 8 mm. No se observa linfonodos mediastínicos aumentados de tamaño. Corazón de tamaño normal. Se observa glándula tiroides aumentada de tamaño, con calcificaciones gruesas intraparenquimatosas, cuyo extremo caudal penetra hacia el tórax.
IMPRESIÓN DIAGNÓSTICA: Hallazgos compatibles con bronquiolitis constrictiva. Atelectasia cicatricial del lóbulo superior derecho, con imagen nodular parcialmente calcificada central posiblemente benigna. Bronquiectasias del segmento superior del lóbulo inferior derecho. Múltiples nódulos pulmonares de aspecto benigno. Bocio intratóracico.